TC DE TÓRAX

HALLAZGOS:
Arbol tráqueo bronquial principal permeable y de calibre conservado. Grandes vasos mediastínicos de trayecto y calibre normales. Pulmones adecuadamente insuflados, no se observan condensaciones. No se observa derrame pleural ni neumotórax. Corazón de tamaño normal. Leve derrame pericárdico. Adenopatías axilares bilaterales de hasta 28 mm. No se observan linfonodos mediastínicos mayores a 10 mm.

IMPRESIÓN:
Adenopatías axilares bilaterales.